TC de tórax

Antecedentes clínicos:
Sepsis de foco pulmonar.

Hallazgos:
Árbol traqueo-bronquial principal permeable. Foco de condensación que compromete el casi la totalidad del lóbulo inferior izquierdo. Atelectasia de gran parte del lóbulo superior derecho y algunas atelectasias basales derechas. No se observa nódulos sospechosos. No se identifica derrame pleural ni neumotórax. Corazón de tamaño normal. Leve dilatación de la aorta ascendente, mide 41 mm. El tronco de la arteria pulmonar mide 31 mm. Algunas placas ateromatosas en el arco aórtico. No se identifica adenopatías mediastínicas ni hiliares. No se lentifica lesiones traumáticas ni destructivas en el esqueleto torácico. Aumento de tamaño difuso de la glándula tiroides.

Impresión diagnóstica:
Foco de condensación del lóbulo inferior izquierdo. Atelectasia parcial del lóbulo superior derecho. Ateromatosis aórtica. Leve dilatación de aorta ascendente y del tronco pulmonar. Bocio difuso.